Tomografía computada de tórax

Hallazgos:
Tráquea y bronquios principales permeables. Pulmones adecuadamente insuflados. No se observan focos de condensación. Pequeñas atelectasias bibasales. Se han hecho evidentes múltiples nódulos pulmonares, a modo de ejemplo nódulo de 7 mm en LID (imagen 97) y nódulo de 5 mm en LM (imagen 73), que en estudio previo no eran visibles. Otros nódulos, de menor tamaño, y de predominio subpleural, han aumentado su diámetro respecto a estudio previo, y otros han permanecido estables. Engrosamiento fusiforme extrapulmonar, probablemente pleural nodular en relación al segmento anterior del LSD, de 15 mm, no presente en estudio previo. No se observa derrame pleural. Pericardio sin alteraciones. Corazón de tamaño normal. Grandes vasos mediastínicos de calibre y trayecto conservado. Linfonodos mediastínicos e hiliares menores a 10 mm. Adenopatías paraesofágicas bajas de hasta 11 mm en su eje menor. No se observan lesiones traumáticas ni infiltrativas evidentes en el esqueleto torácico. Imagen renal cortical derecha de aspecto quístico.

Impresión:
Múltiples nódulos pulmonares y pleurales bilaterales, han aumentado de tamaño y número respecto al año 2013. Adenopatías paraesofágicas bajas.